TOMOGRAFÍA COMPUTADA DE TÓRAX

HALLAZGOS:
Traquea y bronquios fuentes permeables. Bronquiectasias en el lóbulo medio. No se observan focos de condensación. Pequeños nodulos pulmonares centrolobulillares bilaterales, muchos de ellos cavitados, sin predominio en el eje craneo caudal. Leve enfisema paraseptal y centrolobulillar bilateral. Algunas imágenes quísticas pequeñas en la periferia de los lóbulos inferiores. Opacidades reticulares y en vidrio esmerilado pulmonares periféricas, mayores hacia las bases, con escasas bronquiolectasias por tracción. No se observa derrame pleural. Grandes vasos mediastínicos de calibre conservado, con placas de ateroma calcificadas parietales aórticas. Corazón de tamaño normal. Calcificaciones en arterias coronarias. Linfonodos mediastínicos de tamaño normal. Pequeña hernia diafragmática posterior derecha con contenido adiposo. Algunas imágenes focales hepáticas hipodensas, posiblemente quistes, el mayor de 30 mm. Calcificación de 2 mm en el seno renal derecho que pudiera corresponder a cálculo.

IMPRESIÓN:
Pequeños nodulos pulmonares cavitados centrolobulillares que posiblemente representan una enfermedad reactiva de la vía aérea pequeña ¿nodulos meningoteliales?. El compromiso de las bases pulmonares hace poco probable una Histiocitosis de Celulas de Langerhans. Signos de enfermedad pulmonar difusa inicial con escasos elementos de fibrosis. Enfisema pulmonar leve.